TOMOGRAFÍA COMPUTADA DE TÓRAX
HALLAZGOS: Aorta ascendente, arco aórtico y descendente en su segmento torácico son de calibre normal. Miden 28, 21 y 20 mm respectivamente. Placa mixta calcificada en el arco aórtico. No se identifica hematomas, flaps de disección ni úlceras. Vasos supraaórticos de calibre normal, sin alteraciones. Resto de grandes vasos mediastínicos de calibre y trayecto conservados. En el territorio vascular pulmonar no se observan defectos de llene que sugieran trombos. Corazón de tamaño normal con relación VD/VI<1. Algunas placas calcificadas de arterias coronarias. Superficie pleural y pericardio sin alteraciones. Árbol traqueo-bronquial principal permeable. No se observa imágenes de condensación. Pequeña opacidad nodular en vidrio esmerilado de 10 mm en el segmento basal posterior del lóbulo inferior izquierdo (Imagen 196). En el segmento apicoposterior del lóbulo superior izquierdo se observa una calcificación con algunas bandas reticulares, de aspecto cicatricial. No se observa linfonodos mediastínicos aumentados de tamaño. Esófago de grosor conservado. Esqueleto torácico sin lesiones traumáticas ni infiltrativas evidentes. Tiroides presenta algunas imágenes nodulares hipodensas de hasta 10 mm.
IMPRESIÓN: Sin hallazgos sugerentes de enfermedad aórtica aguda. Ateromatosis aórtica y de vasos coronarios. Pequeña opacidad nodular en vidrio esmerilado basal izquierda, inespecífica. Nódulos tiroídeos.